Descripción de hallazgos: Disminución de volumen del campo pulmonar derecho, con engrosamiento pleural difuso a derecha, e imágenes densas perifericas en la base, secundarias a pleurodesis. Traquea y bronquios principales permeables. Opacidad focal de contorno espiculado en el lobulo superior derecho sin variaciones. Presenta una extensión hacia el lobulo medio y luego hacia el lobulo inferior derecho, las que tampoco han variado. Disminución de volumen del lobulo medio. Pequeños nódulos pulmonares a izquierda, sin variaciones. No se han agregado nuevos nódulos pulmonares. Grandes vasos de configuración y calibre normal. Corazón de tamaño conservado. Linfonodos retrocrurales sin variaciones.
Impresión diagnóstica: Control Ca pulmonar, sin variaciones.